Tomografía computada de tórax

Descripción de hallazgos:
Tráquea y bronquios principales permeables. Pulmones adecuadamente insuflados. No se observa focos de condensación. No se observa nódulos pulmonares mayores de 4 mm. Pleuras y pericardio normales. Corazón de tamaño normal. Grandes vasos mediastínicos de calibre y trayecto conservados. Linfonodos hiliares y mediastínicos normales. Esqueleto torácico sin lesiones traumáticas ni infiltrativas evidentes. Persiste foco de enostosis en cuerpo vertebral de T10 de similar aspecto y tamaño a tomografía previa.

Impresión diagnóstica:
Examen sin evidencias de diseminación tumoral al tórax.